Informe de TC de tórax

Antecedentes clínicos de disnea atípica en estudio. Antecedentes de colagenopatía intersticial en el 2015. Se dispone de tomografía computada previa del 28 de julio del 2015 para comparar. Hallazgos. Tráquea y bronquios permeables. Se han resuelto focos de relleno alveolar perilobular bibasal y vidrio esmerilado peribroncovasculares visible en estudio previo. Persisten algunas bronquiectasias cilíndrica en segmento basal posterior del lóbulo inferior derecho en relación a la banda cicatricial. Nódulos de 4 mm con calcificación periférica en lóbulo superior derecho y de 3mm en LID, sin variaciones de tamaño. Linfonodos intrapulmonar en lóbulo medio y lóbulo inferior izquierdo de 3 mm. No se han agregado áreas de condensación ni nódulos pulmonares. No hay evidencias de derrame pleural. Corazón de tamaño normal. Arteria pulmonar de calibre conservado. Aorta calibre de tamaño. Tronco vasculares supraaórticos de calibres conservados. Linfonodos hiliares y mediastínicos de tamaño normal Esófago sin alteraciones. Cambios postquirúrgicos de tiroidectomía. No se han agregado lesiones óseas.

Impresión:
Resolución de rellene alveolar y vidrio esmerilado bibasales concordantes con neumonía organizativa tratada. Algunas bronquiectasias y bandas cicatriciales en ellóbulo inferior derecho. Nódulos pulmonares estables. Resto sin cambios.